Tomografía computada de tórax

Descripción de hallazgos:
Extensa condensación neoplásica en lóbulos superior derecho y medio, que presenta aumento de tamaño respecto a examen previo, mayor compromiso broncovascular, con extensión a mediastino comprometiendo hacia medial hasta la carina. Ha aumentado el componente atelectásico, presenta áreas con densidad líquida y hacia anterior borra el plano adiposo extrapleural. Nuevas lesiones nodulares en el lóbulo inferior derecho y extenso vidrio esmerilado mente en el segmento basal posterior. Múltiples nódulos pulmonares sólidos y subsólidos bilaterales, mas de 20, que han aumentado en número, densidad y tamaño. Enfisema paraseptal sustancial en los lóbulos superiores. Pericardio sin alteraciones, no se observa derrame pleural. Múltiples adenopatías mediastínicas y supraclaviculares bilaterales que han aumentado de tamaño respecto a examen previo, la más grande de 21 mm cervical inferior derecha (previo 15 mm). Han aparecido adenopatías retropectorales derechas de hasta 11 mm en el eje menor. Corazón de tamaño normal Grandes vasos mediastínicos de calibre y trayecto normales. Foco de enostosis en pedículo izquierdo del 6to cuerpo vertebral, esqueleto torácico sin lesiones destructivas. Reservorio de quimioterapia en zona pectoral derecha con catéter venoso con extremo en vena cava superior.

Impresión:
Extensa condensación neoplásica pulmonar derecha que invade mediastino, de mayor tamaño que en examen previo. Aumento de compromiso pulmonar bilateral y mediastínico. Leve enfisema pulmonar.